Informe de TC de tórax
Antecedentes clínicos: Síncope el estudio. Obs tromboembolismo pulmonar.
Descripción de hallazgos: En el territorio vascular pulmonar no se observan defectos de llene que sugieran trombos. El tronco de la arteria pulmonar de calibre conservado mide 20 mm. Corazón de tamaño normal. No se observan signos de sobrecarga derecha. Aorta torácica trayecto y calibre conservado. Linfonodos hiliares y mediastínicos de tamaño normal. Tráquea y bronquios permeables. Atelectasias basales posteriores bilaterales. Estructura ósea sin lesiones. Líquido libre intraabdominal.
Impresión: Examen sin hallazgos sugerentes de tromboembolismo pulmonar. Atelectasias posteriores bilaterales.